Hallazgos: Árbol tráqueo-bronquial principal permeable. Grandes vasos mediastínicos de trayecto y calibre normal. Escasas placas de ateroma calcificadas parietales aórticas. Pulmones bien insuflados, sin imágenes de condensación. Nódulo de 4 mm en el segmento superior del LID (imagen 65). Nódulo de 2 mm en el segmento lateral del lóbulo medio. Nódulo de 4 mm en el segmento basal lateral del LII (imagen 110). Nódulo de 5 mm paracisural con aspecto de linfonodo intrapulmonar en el segmento superior del lobulo inferior izquierdo. No se observa derrame pleural. No se observa linfonodos mediastínicos aumentados de tamaño. Corazón de tamaño normal. Cambios degenerativos de la columna torácica.
Impresión: Nódulos pulmonares de naturaleza indeterminada. Ateromatosis aortica.